Tomografía computada de tórax

Hallazgos:
Cánula de traqueostomía con extremo distal a 60 mm de la carina. Se han retirado ambos tubos de drenaje pleural. Resolución del neumotórax bilateral. Las atelectasias del lóbulo inferior del izquierdo y parciales del lóbulo inferior derecho sin variaciones significativas. No se observa focos de condensación. Discreto aumento del derrame pleural izquierdo, con densidad líquida. El derrame pleural derecho laminar no presenta cambios significativos. No se identifican linfonodos mediastínicos mayores de 10 mm. Corazón de tamaño normal. Catéter venoso central periférico derecho sin cambios. Persisten pequeños defectos de llene en el tronco venoso braquiocefálico y en vena yugular izquierda, que corresponden a trombo. Disminución de calibre de la vena yugular interna derecha. Persiste imagen adherida al catéter venoso derecho con trayecto de la vena cava superior sugerente de un trombo. Cambios post quirúrgicos de esternotomía media con suturas metálicas, continuas. Sonda enteral con extremo distal infradiafragmático.

Impresión:
Resolución de neumotórax bilateral. Leve derrame pleural izquierdo, con discreto aumento. Derrame pleural laminar derecho, sin cambios. Atelectasias bibasales sin cambios. Trombos en vena yugular izquierda y tronco venoso braquiocefálico y pequeño trombo adherido al catéter venoso derecho, sin cambios.